Tomografía computada de tórax
Hallazgos: Árbol traqueo-bronquial principal permeable. Atelectasias subsegmentarias lineales bibasales. Pequeño nódulo paracisural adyacente a la cisura menor del 3 mm, sin cambios respecto a estudio previo (imagen 152). Superficies pleurales y pericardio sin alteraciones. Corazón de tamaño normal. Grandes vasos mediastínicos de trayecto y calibre normales. Linfonodos hiliares y mediastínicos normales. Múltiples lesiones hipodensas vertebrales, de aspecto no agresivo, sin variaciones al comparar con examen previo.
Impresión diagnóstica: Atelectasias lineales bibasales. Pequeño nódulo pulmonar sin cambios.